Informe de TC de tórax
Hallazgos: Vía aérea central principal permeable. No se identifican focos de condensación ni nódulos pulmonares de aspecto sospechoso. Finas bandas atelectásicas bibasasles. Superficies pleurales y pericardio sin alteraciones. Grandes vasos mediastínicos de calibre y trayecto conservado. Corazón de tamaño normal. No se identifican adenopatías mediastínicas. Esqueleto torácico sin lesiones agresivas.
Impresión: Estudio sin signos de diseminación torácica de primario conocido.